Informe de TC de tórax

Descripción de hallazgos:
Examen técnicamente adecuado, con buena opacificación de la arteria pulmonar y sus ramas. No se observan defectos de llene en el árbol arterial pulmonar compatibles con trombos. Tronco de la arteria pulmonar levemente dilatado de 31 mm de diámetro. Corazón aumentado de tamaño, con relación VD/VI menor a 1. Ateromatosis aortica mixta. Dilatación de arterias bronquiales. No se observan linfonodos mediastínicos aumentados de tamaño. Superficies pleurales y pericardio sin alteraciones. Árbol traqueo-bronquial principal permeable. Pulmones adecuadamente insuflados, sin imágenes de condensación neumónica ni nódulos sólidos mayores de 3mm. Nódulos centrolobulillares en vidrio esmerilado, difusos. Secuela apical bilateral mayor a derecha con bronqiectasias y retracción pleural y de estructuras del hilio derehco. Hernia hiatal y dilatación esofágica. Imágenes quisticas en seos renales bilaterales, quistes parapiélicos? Diverticulos de colon sin evidencas de complicación.

Impresión diagnóstica:
Examen sin evidencias de tromboembolismo pulmonar. Bronquiectasias biapicales mayor a derecha. Nódulos centrolobulillares difusos. Cardiomegalia. Ateromatosis aortica Hernia hiatal y dilatación esofágica. Divertículos de colon sin evidencias de complicación. Imágenes quísticas en ambos riñones.